Tomografía computada de tórax

Hallazgos:
Se logra adecuado contraste a nivel de arteria pulmonar y ramas segmentarias. No se observa defectos de llene sugerentes de trombos. Arteria pulmonar a nivel de la bifurcación es de calibre aumentado, mide 38 mm. La aorta ascendente mide 33 mm, con calcificaciones en el arco, aorta descendente, coronarias y vasos supraaórticos. Las cámaras cardiacas derechas están aumentadas de tamaño, con rectificación de septo y con relación VD/VI mayor a 1. Pericardio sin alteraciones. Calcificación del anillo mitral. Árbol tráqueo-bronquial principal permeable. Opacidad de relleno alveolar redondeada de baja densidad en el segmento anterior del lóbulo superior derecho en contacto con la pleura mediastínica. Enfisema panlobular de los lóbulos superiores y centrolobulillar severo en lóbulos medio e inferiores. Moderado derrame pleural derecho, asociado a atelectasia basal posterior. Linfonodos mediastínicos prevascular derecho, paratraqueal inferior derecho e hiliares derechos aumentados de tamaño hasta 12 mm. No se observa lesiones infiltrativas del esqueleto óseo. Múltiples lesiones hepáticas nodulares hipodensas. Quistes renales.

Impresión:
Examen negativo para tromboembolismo pulmonar. Signos de hipertensión pulmonar. Ateromatosis aorto-coronaria y de vasos supraaórticos. Enfisema pulmonar severo. Condensación nodular del lóbulo superior derecho, que puede ser de origen inflamatorio o neoplásico. Adenopatías mediastínicas e hiliares derechas. Derrame pleural derecho moderado. Múltiples lesiones hepáticas, se sugiere estudio dirigido.